TC de tórax

Descripción de hallazgos:
Se obtuvo una representación adecuada del territorio arterial pulmonar por medio de la inyección de contraste endovenoso. El tronco de la arteria pulmonar mide 2.5 cm. Se observa adecuada permeabilidad hasta el nivel segmentario en ambos pulmones, no demostrando imágenes sugerentes de trombo. Corazón de tamaño normal, relación de diámetro entre ventrículo derecho y ventrículo izquierdo menor a 1. No hay imágenes sugerentes de trombo intracavitario. No observo derrame pericárdico. Esófago torácico de características normales. Pulmones hipoinsuflados, no observo imágenes de condensación ni compromiso intersticial.

Impresión:
Sin evidencias de tromboembolismo pulmonar actual.